TOMOGRAFÍA COMPUTADA DE TÓRAX

DESCRIPCIÓN DE HALLAZGOS:
Vía aérea principal permeable. Derrame pleural izquierdo moderado, con densidad de agua, sin signos de loculación, mayor que en examen previo. Leve neumotórax izquierdo. Contenido hiperdenso en el receso anterior y basal del espacio pleural izquierdo. Bandas atelectásicas basales derechas y atelectasia parcial del lóbulo inferior izquierdo. No se observa focos de condensación ni nódulos pulmonares de carácter sospechoso. Grandes vasos mediastínicos permeables y de calibre normal. Corazón de tamaño normal. Leve derrame pericárdico, de menor cuantía que en examen previo, no se observa realce de las hojas pericárdicas. No se observan colecciones mediastínicas y prácticamente se han resuelto completamente los cambios inflamatorios en el mediastino. No se observaron adenopatías por criterio tamaño. Mínimo enfisema de partes blandas supraclavicular y torácico izquierdo. Sin lesiones óseas de carácter agresivo.

IMPRESIÓN:
Hidroneumotórax izquierdo, con mayor cuantía del derrame pleural. Disminución del derrame pericárdico.